TC de tórax

Hallazgos:
Árbol traqueo-bronquial principal permeable. Atelectasias subsegmentarias bibasales. No se observan focos de condensación. Numerosos nódulos sólidos pulmonares bilaterales, el mayor de ellos en el segmento basal anterior del lóbulo inferior derecho de 5 mm. Se observan otros 4 nódulos en el lóbulo superior derecho de hasta 4 mm y 7 nódulos en el lóbulo superior izquierdo de hasta 3 mm. Mínimo derrame pleural derecho. Grandes vasos mediastínicos de calibre y trayectos conservados. Tronco de la arteria pulmonar de calibre normal, mide 28 mm. Ateromatosis cálcica aorto-coronaria y de vasos supraaórticos. Clips metálicos de revascularización miocárdica en mediastino. Corazón aumentado de tamaño, con válvula mitral protésica. Pericardio sin alteraciones. Linfonodos mediastínicos de tamaño conservado. La esternotomía a nivel del manubrio se observa dehiscente y de bordes escleróticos. Hacia distal se observa alambres de esternotomía reforzados con alambres de cercalje longitudinales continuos, con áreas líticas asociado a callos óseos en el tercio medio e inferior esternal. Defecto de las partes blandas preesternales asociado a leve aumento de la densidad del tejido adiposo a este nivel, probablemente en contexto de cambios postquirúrgicos, no se delimitan colecciones. Electrodos en posición pericárdica.

Impresión:
Cambios postquirúrgicos de la pared anterior del tórax en la región pre esternal, con defecto de partes blandas, sin delimitar colecciones. Mínimo derrame pleural derecho. Ateromatosis aorto-coronaria y de vasos supraaórticos. Cambios postquirúrgicos de cirugía de revascularización miocárdica. Nódulos pulmonares bilaterales, no presentes en estudio previo, de naturaleza indeterminada.